HALLAZGOS: Tráquea y bronquios principales permeables y de calibre normal. Bandas lineales atelectásicas subsegmentarias o cicatriciales en los lóbulos inferiores. No se visualizan nódulos pulmonares. Superficies pleurales normales, sin derrame. Grandes vasos de configuración y calibre normal. Ateromatosis aórtica. Calcificaciones en el anillo valvular aórtico. Corazón de tamaño normal. No se observan linfonodos hiliares o mediastínicos aumentados de tamaño. Linfonodos mediastínicos calcificados. No se observan lesiones óseas.
IMPRESIÓN: Examen sin hallazgos sugerentes de diseminación secundaria intratorácica. Ateromatosis aórtica.